Informe de TC de tórax
Hallazgos: Árbol traqueo-bronquial principal permeable. Parénquima pulmonar sin imágenes de condensación ni nódulos sospechosos. Imagen quística pulmonar aislada en segmento posterior de LSD de 7 mm, inespecífica, Corazón de tamaño normal. No se observa derrame pericárdico. Grandes vasos mediastínicos de calibre normales. Origen común desde el cayado aórtico del tronco braquiocefálico derecho y la carótida común izquierda. Pequeño aneurisma del ductus, hacia su aspecto aórtico. No se observan linfonodos mediastínicos aumentados de tamaño. No se observa derrame pleural. Esqueleto torácico sin lesiones óseas destructivas.
Impresión diagnóstica: Examen sin evidencias de diseminación intratorácica de primario conocido.